Tomografía computada de tórax

Descripción de hallazgos:
Examen técnicamente adecuado, con opacificación apropiada de la arteria pulmonar y sus ramas. No se observa defectos de llenado en la circulación arterial pulmonar compatibles con trombos. Arteria pulmonar dilatada, mide 34 mm de diámetro. Corazón aumentado de tamaño con dilatación acentuada de las aurículas y del ventrículo izquierdo. Relación VD/VI < 1. Calcificación del anillo mitral y los velos de la válvula aórtica. Aorta y vena cava superior de calibre normal. Ateromatosis aórtica, de arterias coronarias y troncos arteriales supraórticos. Árbol traqueo-bronquial principal permeable. Los focos de condensación previamente descritos han evolucionado a opacidades en vidrio esmerilado, en este control no se observa condensaciones. Persisten algunas bandas parenquimatosas e imágenes reticulares periféricas en los segmentos basales de los lóbulos inferiores y lateral del lóbulo medio. No se observa derrame pleural ni pericárdico. No se observan linfonodos mediastínicos aumentados de tamaño. Esqueleto torácico sin lesiones de aspecto agresivo. Pequeñas imágenes focales hipodensas hepáticas izquierdas, posiblemente quistes. Nódulo sólido suprarrenal izquierdo de 11 mm.

Impresión:
Examen sin evidencias de tromboembolismo pulmonar. Disminución de los focos de condensación pulmonares derechos. Signos de hipertensión pulmonar. Cardiomegalia, con acentuada dilatación de aurículas y VI. Ateromatosis aortocoronaria y de troncos supraaórticos.